TC de tórax

Descripción de hallazgos:
Árbol traqueo-bronquial principal permeable. Pulmones adecuadamente insuflados, sin imágenes de condensación ni nódulos sospechosos. Superficies pleurales y pericardio sin alteraciones. Corazón de tamaño normal. Grandes vasos mediastínicos de trayecto y calibre normales. No se observan linfonodos mediastínicos aumentados de tamaño. Esqueleto torácico sin lesiones. Espondilosis dorsal multisegmentaria. Nódulos tiroideos bilaterales de predominio a izquierda donde se identifica algunas calcificaciones.

Impresión diagnóstica:
Estudio sin evidencia de metástasis de primario conocido. Bocio nodular.